INFORME DE TC DE TÓRAX

DESCRIPCIÓN DE HALLAZGOS:
Examen técnicamente adecuado, con buena opacificación de la arteria pulmonar y sus ramas. Defecto de llene compatible con tromboembolismo agudo en arteria interlobar derecha y rama arterial segmentaria basal posterior derecha. Tronco de la arteria pulmonar de 32 mm de diámetro, con una relación AP/AO igual a 1. Las arterias pulmonares subsegmentarias presentan calibre aumentado respecto a su unión tejido adyacente. Cámaras cardiacas de tamaño conservado, con relación VD/VI < 1. Válvula protésica mitral. Grandes vasos mediastínicos sin alteraciones. Ateromatosis calcificada coronaria. Mínima ateromatosis cálcica del arco y aorta descendente. No se observan linfonodos mediastínicos aumentados de tamaño. Superficies pleurales y pericardio sin alteraciones. Árbol traqueo-bronquial principal permeable. Pulmones sin imágenes de condensación. Atelectasias subsegmentarias de predominio bibasal. Marcada ascenso del hemidiafragma derecho. Esqueleto torácico sin lesiones. Marcapasos pectoral izquierdo con electrodos ubicados en aurícula y ventrículo derechos. Alambres de esternotomía, el primero y el cuarto desde cefálico a caudal se encuentran discontinuos.

IMPRESIÓN:
Tromboembolismo pulmonar agudo segmentario basal derecho sin signos de sobrecarga ventricular derecha. Discreta dilatación del tronco pulmonar arterial principal y sus ramas segmentarias, hallazgos que puede estar en contexto de hipertensión pulmonar. Algunas atelectasias subsegmentarias bibasales. Marcado ascenso del hemidiafragma derecho. Ateromatosis cálcica coronaria y aórtica.